Tomografía computada de tórax
Descripción de hallazgos: Árbol traqueobronquial principal permeable. Pulmones adecuadamente insuflados, no se observa imágenes de condensación. Nódulo de 3 mm en segmento basal posterior de lóbulo inferior derecho (imagen 186) sin cambios respecto a examen previo. No se observa otros nódulos mayores a 4 mm. Superficies pleurales y pericárdicas sin alteraciones. Corazón de tamaño normal. Grandes vasos mediastínicos de trayecto y calibre normales. No se observan linfonodos mediastínicos aumentados de tamaño. Esqueleto torácico sin lesiones traumáticas ni infiltrativas. Reservorio de quimioterapia en región pectoral derecha, con extremo distal de catéter en vena cava superior. Nódulos tiroideos sin variaciones.
Impresión diagnóstica: Pequeño nódulo pulmonar basal derecho sin cambios.